Descripción de hallazgos: Árbol traqueo-bronquial principal permeable. Moderado derrame pleural derecho, con signos de loculación de aspecto lenticular a nivel superior y posterior, de 4 x 2 cm. Condensación atelectásica de los segmentos posteriores del lóbulo inferior ipsilateral. Condensación y atelectasia de los segmentos basales izquierdos, sin observar derrame. Banda atelectásica lingular. Grandes vasos mediastínicos de calibre normal. La arteria pulmonar con diámetro en límite normal-alto. Linfonodos mediastínicos e hiliares de tamaño normal. Corazón de tamaño conservado. No se observa derrame pericárdico.
Impresión: Derrame pleural a derecha, con signos de loculación. Condensación atelectásica bilateral.